Tomografía computada de tórax
Hallazgos: Vía aérea principal permeable. Engrosamiento difuso de las paredes bronquiales. No se observa focos de condensación. Pequeño nódulo endobronquial de 3 mm en el segmento lateral del lóbulo medio (imagen 124). Otro nódulo de 2 mm en el segmento superior del lóbulo inferior derecho (imagen 148). Ambos nódulos no presentan variaciones. No se observa derrame pleural. Grandes vasos mediastínicos de calibre normal. Corazón de tamaño normal. No se observa derrame pericárdico. Esqueleto torácico sin lesiones destructivas. No se observa adenopatías mediastínicas, hiliares ni axilares. En particular, no es visible la adenopatía paratraqueal superior derecha descrita en examen previo.
Impresión: Pequeños nódulos pulmonares derechos de naturaleza indeterminada, sin cambios. Resolución de la adenopatía paratraqueal superior derecha.